Informe de TC de tórax

Hallazgos:
Pulmones de volumen conservado. Nódulo calcificado de 3.5 mm. de diámetro en el lóbulo superior izquierdo. Arbol tráqueo bronquial principal permeable. No se observa linfonodos mediastínicos aumentados de tamaño . Cámaras cardíacas de tamaño normal. No se observa derrame pleural. Discreta inclinación lateral izquierda del cuerpo al esternón lo que provoca una discreta asimetría de la parrilla costal (variante normal).

Impresión diagnóstica:
Pequeño nódulo calcificado de aspecto benigno.